TC de tórax

Descripción de hallazgos:
Imagen con morfología de semiluna que compromete la pared de la aorta desde su porción ascendente, distal a la emergencia de la arteria CD, hacia distal hasta la aorta abdominal, compatible con hematoma intramural, de leve menor densidad que en examen previo. Este engrosamiento se insinúa en el origen del tronco coronario izquierdo, sin estenosarlo. El diámetro máximo de la aorta ascendente es de 49 mm, de la aorta descendente torácica de 48 mm y el espesor máximo del engrosamiento parietal es de 8 mm, dimensiones que no han variado respecto a examen previo. Calcificaciones parietales en todos los segmentos de la aorta. Orígenes de los troncos supraaórticos permeables, tronco común para las arterias braquiocefálica derecha y carótida común izquierda, algo dilatado, de 20 mm en el origen, la arteria subclavia izquierda nace en forma independiente del arco aórtico, permeable y de calibre normal. Persiste pequeño flap de disección en la aorta descendente, a la altura de la vena pulmonar superior izquierda y a nivel supradiafragmático. Seudoaneurismas de ramas intercostales bajas y arterias bronquiales. Fina lesión intimal en el arco aórtico proximal anterior, también sin cambios. Corazón de tamaño normal. Extensas calcificaciones en el anillo de la válvula mitral. Mínima cantidad de líquido pericárdico, con densidad mayor al agua. Calcificaciones en arterias coronarias. El tronco de la arteria pulmonar permeable, así como sus ramas principales, mide 30 mm. Leve derrame pleural bilateral, con densidad de agua, similar cuantía. Aumento de tamaño de la glándula tiroides. No se observaron adenopatías. Ascenso diafragmático izquierdo. Vía aérea principal permeable. Atelectasia parcial de los lóbulos inferiores. No se observa condensaciones ni nódulos de carácter sospechoso. Esqueleto torácico sin lesiones de carácter destructivo.

Impresión:
Hallazgos compatibles con disección aórtica tipo A de la clasificación de Standford, con trombosis extensa del falso lumen según lo descrito, estable respecto a examen previo. Mínimo hemopericardio. Ateromatosis aortocoronaria. Bocio difuso.